TC DE TÓRAX

ANTECEDENTES:
Síndrome febril en estudio, inmunocompromiso por uso de corticoides. Se compara con tomografía de julio de 2015.

HALLAZGOS:
Vía aérea principal permeable. No se observan focos de condensación. Atelectasia parcial del lóbulo superior derecho y cambios de aspecto cicatricial en las regiones apicales de los pulmones. Tenues opacidades centrolobulillares en vidrio esmerilado en el segmento basal posterior de LII. Densidades reticulares pulmonares bilaterales de distribución periférica, asociadas a bronquiolectasias por tracción, sin cambios significativos. No se observa panalización. No se observa nódulos pulmonares sospechosos. Nódulo calcificado basal posterior derecho, benigno. No se observa derrame pleural. Tronco de la arteria pulmonar aumentado de calibre, mide 31 mm. Calcificaciones parietales aórticas y de troncos supraaórticos. Corazón de tamaño normal. Calcificaciones coronarias. Linfonodos mediastínicos de hasta 11 mm de diámetro menor. Esqueleto torácico sin lesiones infiltrativas.

IMPRESIÓN:
Tenues densidades en vidrio esmerilado en el LII, que pueden ser de origen inflamatorio. Enfermedad pulmonar difusa con elementos de fibrosis, estable. Aumento de calibre del tronco de la arteria pulmonar, sugerente de hipertensión pulmonar. Ateromatosis aortocoronaria y de troncos supraaórticos. Adenopatías mediastínicas.